TC DE TÓRAX

HALLAZGOS:
Tráquea y bronquios principales permeables. Secreciones traqueales y bronquiales bilaterales, asociadas a imágenes de impactación mucosa en la vía aérea distal. En el lóbulo medio, en el segmento lateral, se acompañan de nódulos centrolobulillares con morfología de “árbol en brote”. Nódulo sólido de 8 mm del segmento apical del lóbulo superior derecho (imagen 53), de bordes irregulares, que no ha variado. Otros pequeños nódulos bilaterales menores de 6 mm. Engrosamiento pleuroparenquimatoso de lóbulos superiores. No se observan focos de condensación. Leve enfisema pulmonar paraseptal. Superficies pleurales sin alteraciones. Corazón aumentado de tamaño a expensas de dilatación biauricular. Calcificaciones coronarias y de los planos valvulares. Pericardio fino. Grandes vasos mediastínicos de trayecto y calibre normal. Ateromatosis cálcica de la aorta y de vasos supraaórticos. No se observan linfonodos mayores de 10 mm. Linfonodos paratraqueal derecho, subcarinal e hiliares calcificados. Esqueleto tóracico torácico sin lesiones traumáticas ni destructivas. Microlitiasis renal izquierda. Nódulo suprarrenal izquierdo, con características de adenoma.

IMPRESIÓN:
Nódulos pulmonares bilaterales, con nódulo dominante apical derecho, sin cambios. Se sugiere control en 18-24 meses desde la primera TC. Signos de bronquiolitis en lóbulo medio. Leve enfisema pulmonar. Cardiomegalia. Ateromatosis aortocoronaria.